Antecedentes clínicos de enfermedad mixta del tejido conectivo. Crépitos bibasales. Hallazgos. Tráquea y bronquios de calibre normal, permeables. Focos parcheados de vidrio esmerilado peribroncovascular pulmonar bilateral, de predominio basal, pequeño condensante en aumento posterior de lóbulo superior derecho. Nódulo en vidrio esmerilado en segmento posterior del lóbulo superior derecho de 11 mm. (Imagen 81). No se identificaban otras áreas de condensación. Adquisición en espiración muestra significativo atrapamiento aéreo. No hay evidencias de derrame pleural. Corazón de tamaño normal. Calcificación en arterias coronarias. Arteria pulmonar de calibre conservado. Aorta calibre y trayecto normales, con placas de ateroma calcificadas en las paredes. Tronco vasculares supraaórticos con placas de ateroma calcificadas en orígenes. No se identifican adenopatías en mediastino. Aumento del volumen tiroideo de contornos nodulares con leve extensión intratorácica. Esófago no dilatado. Pared tórax con leve inclinación esternal. No se identifican lesiones óseas. Leves cambios degenerativos dorsolumbares.

Impresión:
Alteración pulmonar difusa con vidrio esmerilado como hallazgo predominante, el diagnóstico diferencial es amplio, si bien en el contexto clínico y la presencia de atrapamiento aéreo hacia más probable que sea manifestación de enfermedad intersticial, otra posibilidad es la infección por germen oportunista. Ateromatosis aortocoronaria. Bocio con extensión intratorácica.